HALLAZGOS:
Examen con artefactos de movimiento respiratorio, que limita el estudio. Vía aérea principal permeable. No se observan imágenes de condensación. Ya no se identifican los focos de relleno alveolar del LID. Han disminuido las atelectasias de ambos lóbulos inferiores, persistiendo solo bandas atelectásicas bibasales, mayores en base pulmonar izquierda. Persisten sin cambios significativos los nódulos sólidos bilaterales, excepto uno localizado en el segmento posterior del LID que previamente medía 7 mm y que actualmente mide 8 mm (imagen 176). Opacidad nodular sólida del segmento apical del LSD, con retracción de la pleura mediastínica (imagen 110), de menor tamaño con respecto a controles previos, actualmente mide 12 x 6 mm (en febrero de 2018 era de 13 x 8 mm). No han aparecido nuevos nódulos pulmonares mayores de 4 mm. Disminución del derrame pleural bilateral, actualmente de leve cuantía y algo mayor a izquierda. Leve cantidad de líquido pericárdico, de menor cuantía respecto estudio previo, con un bolsillo de grosor máximo de 11 mm. Discreto aumento de atenuación del tejido adiposo en mediastino anterior en contexto postquirúrgico, sin delimitarse colecciones en este estudio no contrastado. No se observa linfonodos mediastínicos aumentados de tamaño. Linfonodo mediastínico paratraqueal derecho y cervical derecho calcificados, sin cambios. Ventana aorto - pulmonar libre. Corazón de tamaño normal, con remplazo valvular aórtico. Calcificaciones en vasos coronarios y en el plano valvular mitral. Aorta con numerosas placas ateromatosas cálcicas más prominentes en cayado y porción descendente. Ateromatosis cálcica de vasos supraaórticos. Pequeña hernia hiatal por deslizamiento. Cambios degenerativos de la columna dorsal y leve disminución de altura del aspecto anterior del séptimo cuerpo vertebral dorsal. Esternotomía media con suturas metálicas continuos. No se identifica colecciones mediastínicas en este estudio no contrastado.

IMPRESIÓN:
Cambios postquirúrgicos de plazo valvular aórtico, sin evidencias de colecciones intratorácicas en este estudio no contrastado. Resolución de los focos de relleno alveolar del lóbulo inferior derecho, con disminución de las atelectasias bibasales. Disminución del derrame pleural bilateral, actualmente de leve cuantía. Discreto aumento de tamaño de un nódulo pulmonar de LID, con estabilidad de los restantes nódulos pulmonares. Ateromatosis aorto - coronaria y de vasos supraaórticos.